INFORME DE TC DE TÓRAX
HALLAZGOS: Traquea y bronquios principales permeables Tronco de arteria pulmonar, aorta y vasos supraaorticos de calibre conservado y permeables No se observan linfonodos mediastínicos aumentados de tamaño ni colecciones. Cavidades cardiacas sin alteraciones. No se observa derrame pericardico Parenquima pulmonar de adecuada densidad. No se observa focos de condensación ni nodulos. No se observa derrame pleural ni neumotorax
IMPRESIÓN: Examen sin hallazgos de significado patologico